Informe de TC de tórax

Hallazgos:
Vía aérea principal permeable. Cisura accesoria medial del lóbulo inferior derecho como variante anatómica. Finas bandas atelectásicas bibasales, con pequeña bronquielectasia periférica a izquierda. No se observan focos de condensación. Nódulos de 2 mm ápicoposterior izquierdo (imagen 50 y 76) y en segmento apical de lóbulo superior derecho imagen 61 y 66). Nódulo de 3 mm en el segmento lateral del lóbulo medio (imagen 149), sugerente de impactación mucosa. Leve enfisema paraseptal y trazas de centroacinar. Superficies pleurales sin alteraciones. Corazón de tamaño normal. Pericardio fino. Grandes vasos mediastínicos permeables y de calibre normal. Placas de ateroma parcialmente calcificadas aórticas y supraaórticas. No se observan adenopatías mediastínicas ni axilares. Tampoco se identifican lesiones óseas de aspecto agresivo. Secuela de fracturas costales bajas derechas.

Impresión diagnóstica:
Pequeños nódulos pulmonares bilaterales indeterminados. Leve enfisema pulmonar. Ateromatosis aórtica y supraaórtica.